Hallazgos:
Árbol traqueo-bronquial principal permeable. Atelectasias lineales basales derechas. Pulmones adecuadamente insuflados, sin imágenes de condensación. Nódulo de 3 mm en el lóbulo superior izquierdo (imagen 144) sin cambios. Superficies pleurales y pericardio sin alteraciones. Corazón de tamaño normal. Aorta torácica y arteria pulmonar de calibre conservado. No se observan linfonodos mediastínicos mayores de 10 mm. Esqueleto torácico sin lesiones traumáticas ni infiltrativas evidentes.

Impresión diagnóstica:
Pequeño nódulo pulmonar superior izquierdo sin variaciones. Atelectasias basales derechas.